Informe de TC de tórax
Hallazgos: Examen técnicamente adecuado, con buena opacificación de la arteria pulmonar y sus ramas. Se observan defectos de llene en las arterias segmentarias para los segmentos superior del LID y para el segmento lateral del lóbulo medio. Tronco de la arteria pulmonar de 32 mm de diámetro. Cámaras cardiacas de tamaño conservado, con relación VD/VI < 1. Grandes vasos mediastínicos sin alteraciones. No se observan linfonodos mediastínicos aumentados de tamaño. Pericardio sin alteraciones. Árbol traqueo-bronquial principal permeable. Pulmones adecuadamente insuflados, sin imágenes de condensación ni nódulos. Atelectasias subsegmentarias bibasales, algo mayor a izquierda, asociada a derrame pleural laminar. Esqueleto torácico sin lesiones.
Impresión diagnóstica: Tromboembolismo pulmonar segmentario, según lo descrito, asociada signos de hipertensión pulmonar caracterizado por dilatación del tronco de la arteria pulmonar. Atelectasias subsegmentarias bibasales, algo mayor a izquierda, asociada a derrame pleural laminar izquierdo.